Informe de TC de tórax

Hallazgos:
Bronquio del LSD amputado, Resto del árbol traqueo-bronquial principal permeable. Pulmones adecuadamente insuflados, sin imágenes de condensación. Persiste nódulo en vidrio esmerilado de 5 mm en el segmento apicoposterior del LSI, sin cambios (imagen 88) No han aparecido nódulos de aspecto sospechoso. No se observa derrame pleural ni pericárdico. Corazón de tamaño normal. Grandes vasos mediastínicos de trayecto y calibre conservados. Calcificación del ligamento arteriovenoso. No se observa linfonodos mediastínicos aumentados de tamaño. Cambios degenerativos de la columna dorsal, sin lesiones infiltrativas.

Impresión:
Control de Ca de pulmón sin signos de recidiva. Estabilidad del nódulo de LSI.